Descripción de hallazgos: Árbol traqueo bronquial principal permeable. Sin imágenes de condensación ni nódulos pulmonares. Superficies pleural y pericárdica sin alteraciones. Corazón de tamaño normal. Grandes vasos mediastínicos de calibre y trayecto normales. Ganglios paratraqueales y cervicales inferiores e izquierda que miden hasta 10 mm., sin variación significativa respecto a tomografía previa. Esqueleto torácico sin lesiones destructivas ni infiltrativas evidentes.
Impresión: Leve aumento de tamaño de linfonodos cervicales inferiores y paratraqueales, sin variación respecto a estudio previo, y probablemente sin relevancia clínica.